TC de tórax

Hallazgos:
Vía aérea central permeable. Focos de condensación que contacta la cisura mayor asociado a dos opacidades nodulares adyacentes en el segmento superior del lóbulo inferior izquierdo. No se observa otros focos condensantes ni opacidades en vidrio esmerilado. Leve enfisema paraseptal. Superficies pleurales y pericardio sin alteraciones. Corazón de tamaño normal. No se observa linfonodos mediastínicos aumentados de tamaño. Tampoco se identifican lesiones óseas de aspecto agresivo. Esclerosis y disminución de altura de la plataforma superior del cuerpo vertebral T6. Fractura antigua costocondral del noveno arco costal derecho.

Impresión:
Foco de condensación en LII. Hallazgo atípico para neumonía por COVID-19. Considerar etiología bacteriana. Leve enfisema paraseptal. Fractura por aplastamiento de la plataforma superior del cuerpo vertebral T6.